TC DE TÓRAX
DESCRIPCIÓN DE HALLAZGOS: Árbol traqueo-bronquial principal permeable. Pulmones in imágenes de condensación, con una pequeña imagen quística de 9 mm en segmento basal posterior del lóbulo inferior izquierdo, posiblemente quiste enfisematoso. Nódulo de 6 mm en la língula (imagen 77). Superficies pleurales y pericardio sin alteraciones. Corazón de tamaño normal. Grandes vasos mediastínicos de trayecto y calibre normales, el tronco de la arteria pulmonar mide 26mm. No se observan linfonodos mediastínicos aumentados de tamaño. Tejido tímico en mediastino anterior. Hernia hiatal, con ascenso de fondo gástrico. Esqueleto torácico sin lesiones.
IMPRESIÓN: Pequeño nódulo pulmonar izquierdo de naturaleza indeterminada. Hernia hiatal.